Tomografía computada de tórax

Hallazgos:
Vía aérea principal permeable. Escasas secreciones traqueales. Nódulo de 3 mm apical derecho sugerente de impactación mucosa (imagen 77). Nódulo de 2 mm en el mismo segmento (imagen 83), sin cambios. No han aparecido nuevos nódulos. No se observan focos de condensación. Quiste aéreo del lóbulo superior derecho, sin cambios. Finas bandas atelectásicas en lóbulo medio, língula y lóbulo inferior izquierdo, sin cambios. Superficies pleurales y pericardio sin alteraciones. Dilatación del VD. Tronco arteria pulmonar mide 28 mm. Dilatación de la raíz y región ístmica aórtica, sin cambios. Dispositivo de cierre del ducto arterioso. Placas de ateroma mixtas en el arco aórtico y troncos supraaórticos. No se observa linfonodos aumentado de tamaño. Esqueleto torácico sin lesiones de aspecto agresivo. Lesión esclerótica con contenido adiposo en quinto arco costal izquierdo, sin cambios.

Impresión:
Pequeño nódulo pulmonar en el lóbulo superior derecho, estable. Resto sin cambios significativos consignar.